TC DE TÓRAX

HALLAZGOS:
Árbol traqueo-bronquial principal permeable. Nódulos subsólidos en el lóbulo superior izquierdo, uno de ellos espiculado, ubicado en el segmento superior de la língula, mide 8 mm. Otro en el segmento apicoposterior del lóbulo superior izquierdo, también de 8 mm. Pequeño nódulo sólido de 4 mm en el segmento apicoposterior a izquierda. Algunas opacidad periféricas en vidrio esmerilado que pueden estar en contexto de hipoinsuflación. No se observan focos de condensación. Superficies pleurales y pericardio sin alteraciones. Corazón de tamaño normal. Grandes vasos mediastínicos de trayecto y calibre normales. Ateromatosis aorto-coronaria y de vasos supraaórticos. Adenopatía en ventana aorto-pulmonar de 12 mm en su eje menor y otra paratraqueal inferior izquierda de hasta 10 mm. Esqueleto torácico sin lesiones traumáticas ni infiltrativas evidentes. Camboios degenerativos de columna dorsal.

IMPRESIÓN:
Nódulos pulmonares subsólidos y otro sólido en el lóbulo superior izquierdo, indeterminados. Adenopatías mediastínicas aisladas. Ateromatosis aorto-coronaria y de vasos supraaórticos.